TOMOGRAFÍA COMPUTADA DE TÓRAX

DESCRIPCIÓN DE HALLAZGOS:
Vía aérea principal permeable. No se observa focos de condensación ni nódulos pulmonares sospechosos. No se observa derrame pleural . Grandes vasos mediastínicos permeables y de calibre normal. Corazón de tamaño normal. No se observa adenopatías mediastínicas, hiliares ni axilares. Esqueleto torácico sin lesiones destructivas.

IMPRESIÓN DIAGNÓSTICA:
Sin hallazgos patológicos.